Informe de TC de tórax
Hallazgos: Examen técnicamente adecuado, con buena opacificación de la arteria pulmonar y sus ramas. No se observan defectos de llene en el árbol arterial pulmonar compatibles con trombos. Tronco de la arteria pulmonar de 23 mm de diámetro. Corazón levemente aumentado de tamaño, con relación VD/VI < 1. Grandes vasos mediastínicos sin alteraciones. Con algunas placas ateromatosas parcialmente calcificadas de la aorta y troncos supra-aórticos. La arteria carótida común izquierda nace del tronco braquiocefáliaco. No se observan linfonodos mediastínicos aumentados de tamaño. Superficies pleurales y pericardio sin alteraciones. Árbol traqueo-bronquial principal permeable. Pulmones adecuadamente poco insuflados. Se identifican múltiples imágenes nodulares sólidas de hasta 32 mm de leve mayor tamaño respecto a examen previo. Han aparecido además focos de condensación bibasales posteriores, el derecho con broncograma aéreo, se asocian a pequeños focos de relleno alveolar circundantes, más hacia la base izquierda. Espondilosis dorsal. Nódulos tiroideos bilaterales, de hasta 33 mm en el lóbulo izquierdo.
Impresión diagnóstica: Examen sin evidencias de tromboembolismo pulmonar. Focos de condensación bibasales, que pueden ser de origen infeccioso o atelectásico. Múltiples nódulos sólidos pulmonares bilaterales, impresiona corresponder a metástasis de primario conocido, de leve mayor tamaño respecto a examen previo. Nódulos tiroideos bilaterales, que se sugiere evaluar con ecografía en forma diferida..